TOMOGRAFÍA COMPUTADA DE TÓRAX
HALLAZGOS: Árbol traqueobronquial permeable. Nódulo periférico de 3 mm. de diámetro en el segmento apical del lóbulo superior derecho. Nódulo periférico de 4 mm. de diámetro en el segmento anterior del lóbulo superior izquierdo. Nódulo de 4 mm. de diámetro en el segmento basal antero medial del lóbulo inferior izquierdo. Tenue opacidad nodular de 5 mm. de diámetro en el segmento basal lateral del lóbulo inferior izquierdo. Se observa linfonodos mediastínicos para traqueales derechos discretamente aumentados de tamaño el mayor de ellos de aproximadamente de 13 mm. de diámetro.
IMPRESIÓN: Pequeños nódulos pulmonares de naturaleza indeterminada. Adenopatías mediastínicas.